Tomografía computada de tórax
Hallazgos: Árbol traqueo-bronquial principal permeable. Pulmones adecuadamente insuflados, con incontables focos bilaterales de condensación, de distribución miliar, de predominio perihiliar peribroncovascular. Leve derrame pleural derecho y mínimo a izquierda. Superficie pericárdica sin alteraciones. Corazón de tamaño normal. Grandes vasos mediastínicos de trayecto y calibre normales. Múltiples adenopatías mediastínicas, algunas de ellas confluentes, alcanzando los 55mm a nivel subcarinal. Esqueleto torácico sin lesiones de aspecto agresivo.
Impresión diagnóstica: Multiples focos de condensación en patrón miliar, sugerentes de compromiso inflamatorio-infeccioso por TBC